TC de tórax
Descripción de hallazgos: Árbol traqueo-bronquial principal permeable. Pulmones sin imágenes de condensación Las opacidades reticulares y en vidrio esmerilado bilaterales de predominio basal y periférico, así como las bronquiolectasias en los lóbulos inferiores y língula no muestran cambios. No se observa panalización Nódulo sólido en segmento medial del lóbulo medio, sin cambios significativos. No han aparecido nuevos nódulos. Superficies pleurales y pericardio sin alteraciones. Corazón de tamaño normal. Grandes vasos mediastínicos de trayecto y calibre normales. Calcificaciones parietales aorticas y en troncos supraaórticos. El tronco de la arteria pulmonar mide 25mm. Linfonodos mediastínicos sin cambios Esqueleto torácico sin lesiones de aspecto agresivo.
Impresión: Enfermedad pulmonar intersticial difusa fibrosa estable. Resto de examen sin cambios significativos respecto a estudio previo.